TC DE TÓRAX
DESCRIPCIÓN DE HALLAZGOS: Traquea y bronquios permeables, de calibre normal. Enfisema pulmonar centro lobulillar y paraseptal mayor en los lóbulos superiores. No se observan nódulos pulmonares mayores de 3 mm. Superficies pleurales normales. Grandes vasos de trayecto y calibre conservado. Corazón de tamaño normal. Linfonodos mediastínicos, hiliares y parietales sin alteraciones.
IMPRESIÓN DIAGNÓSTICA: Enfisema pulmonar.